Hallazgos: Árbol traqueo-bronquial principal permeable. Tubo endotraqueal bien posicionado, a 50 mm de la carina. Sonda enteral avanzada a abdomen. Vía venosa yugular derecha con extremo distal en vena cava superior. Moderado enfisema pulmonar centrolobulillar y paraseptal bilateral de mayor predominio en los ápices. Nódulos centrolobulillares bilateral, algunos de ellos con morfología en árbol en brote, especialmente en el lóbulo inferior izquierdo. Focos de condensación bilaterales de distribución parcheada, de predominio peribroncovascular, el de mayor tamaño en el lóbulo inferior izquierdo y algunos periféricos a izquierda. Pequeños nódulos pulmonares bilaterales menores de 4 mm. Engrosamiento pleural apical izquierdo, con algunos fenómenos de retracción del parénquima, de aspecto cicatricial. Engrosamiento del intersticio axial y en menor medida del intersticio periférico, especialmente en las bases. Derrame pleural bilateral laminar. Discreto aumento de tamaño de las aurículas. Mínimo derrame pericárdico. Grandes vasos mediastínicos de calibre y trayecto normales. Ateromatosis aortica y coronaria Linfonodos aumentados de tamaño cervicales inferiores izquierdos, paratraqueales derechos inferiores, subcarinales, paraesofágicos izquierdos e hiliares izquierdos de hasta 14 mm en el eje menor.
Impresión: Hallazgos compatibles con neumonía multifocal, pudiera ser de origen inflamatorio - infeccioso. Signos de edema pulmonar. Enfisema pulmonar Derrame pleural bilateral laminar. Adenopatías mediastínicas e hiliares izquierdas. Ateromatosis aorto-coronaria.